INFORME DE TC DE TÓRAX
HALLAZGOS: Medidas de la aorta: Segmento Medida (mm) Anillo valvular aórtico 25,3 x20,9 Perimetro anillo 80 Area anillo 4,9 cm2 Porción sinusal 31x 33 Altura senos de Valsalva (velo nativo/UST) 17 Unión sino-tubular 26 Aorta ascendente 34 Arco aórtico transverso 25 Istmo 27 Aorta descendente 22 Aorta intradiafragmática 20 Aorta a la altura del tronco celíaco 18 Aorta a la altura de la arteria mesentérica superior 16 Aorta a la altura de las arterias renales 16 Aorta infrarrenal 15 Tracto de salida del VI: 25 x 20 mm Distancia coronaria derecha / anillo: 12 Distancia coronaria izquierda/anillo: 10 Angulo válvula/horizontal 45° Distancia anillo tronco arterial innominado: 92 Accesos iliofemorales: Derecha: calcificación y tortuosidad leves en segmento iliaco común. Diámetro mínimo de 8 mm en femoral común. Izquierda: calcificación y tortuosidad leve. Diámetro mínimo 7 mm en segmento iliaco externo. Aorta torácica de calibre y trayecto conservados en todos sus segmentos. Presenta calcificaciones en su pared. Válvula aórtica de morfología tricuspidea, con calcificaciones gruesas y engrosamiento comisural. Tronco de la arteria pulmonar de 34 mm de diámetro. Troncos arteriales supraaórticos de aspecto elongado, con calcificaciones parietales. Diámetro mínimo subclavia derecha: 7 mm . Subclavia izquierda 4 mm (por angulacion). Corazón aumentado de tamaño aumentado. Engrosamiento de difuso del miocardio ventricular izquierdo, que mide hasta 15 mm. Calcificaciones coronarias. Calcificación del anillo mitral. Linfonodos paratraqueales superiores, inferiores y subarótico aumentados de tamaño, miden hasta 11 mm. Derrame pleural bilateral de leve cuantía, mayor a izquierda, con densidad líquida. Árbol traqueo-bronquial principal permeable. Mínimo engrosamento septal en lóbulos inferiores. Atelectasia en segmentos basales posteriores y laterales de los lóbulos inferiores. Pequeñas lesiones hepáticas de aspecto quístico. Tenues densidades parcheadas bilaterales en vidrio esmerilado. Quiste simple renal izquierdo de 23 mm. Divertículos colónicos. Lesión de estirpe lipomatosa en el plano celular subcutáneo de la pared anterolateral derecha del abdomen. Edema del plano celular subcutáneo tóraco-abdominal.
IMPRESIÓN DIAGNÓSTICA: Estenosis aortica severa. Accesos vasculares iliofemorales adecuados, de mejor calibre a derecha.